Tomografía computada de tórax
Descripción de hallazgos: Vía aérea principal permeable. Engrosamiento bronquial difuso, hallazgo esperable para la edad. Foco de condensación en segmento apicoposterior del lóbulo superior izquierdo. Imagen nodular, lobulada, de 28 mm en segmento basal posterior del lóbulo inferior izquierdo. No se observa derrame pleural ni pericárdico. Corazón de tamaño normal. Ateromatosis coronaria. Grandes vasos del mediastino de calibre normal. Ateromatosis aórtica. Adenopatías mediastínicas a aisladas de hasta 10 mm, posiblemente reactivas. Osificación multisegmentaria ligamento longitudinal anterior. Foco de condensación ósea en T5.
Impresión diagnóstica: Condensación en el segmento apicoposterior del lóbulo superior izquierdo. Nódulo basal izquierdo, sospechoso. Adenopatías mediastínicas aisladas, posiblemente reactivas. Ateromatosis aortocoronaria. Hallazgos sugerentes de DISH.